TC de tórax
Hallazgos: Tráquea y bronquios principales permeables. Grandes vasos mediastínicos de trayecto y calibre normal, con algunas calcificaciones parietales en arco aórtico. Extenso enfisema paraseptal y centrolobulillar de predominio en ápices pulmonares, con una bula de 28 mm en la base del pulmón derecho. Se identifican múltiples nódulos pulmonares bilaterales, el mayor de ellos de bordes lobulados en el segmento superior del LSD de 2,7 x 2,4 cm de diámetro mayor. Otros nódulos se identifican en los segmentos: - Lingular superior del LSI de 3,5 mm - Superior del LII de 3 y 3,5 mm - Basal anteromedial del LII de. 6 mm - Apical del LSD de 3,5 y 5 mm - Basal lateral del LID 2 mm Corazón de tamaño normal. Nódulo tiroideo izquierdo, hipodenso de 10 mm. Leve dilatación de la porción toráxica del esófago
Impresión: Múltiples nódulos pulmonares bilaterales que pudiesen estar en el contexto de diseminación intra torácica de patología de base. Extenso enfisema pulmonar.